TC de tórax

Hallazgos:
Tráquea y bronquios permeables y de calibre normal. Se observan nódulos en los siguientes segmentos: Segmento Medida (mm) Anterior del lóbulo superior derecho tres nódulos de 4, 4 y 3 Lateral del lóbulo medio. 3 Superior del lóbulo inferior derecho 3 Anterior del lóbulo superior izquierdo 2 Língula Dos nódulos de 6 y 3 Antero medial del lóbulo inferior izquierdo 6 Superficies pleurales normales. Grandes vasos de configuración y calibre normal. Calcificaciones parietales aórticas y en arterias coronarias. Corazón de tamaño normal. Linfonodos mediastínicos sin alteración. Quiste hepático en el lóbulo derecho de 9 mm. Pequeña lesión focal en el lóbulo hepático izquierdo de 6 mm, posiblemente también un quiste. Quistes renales izquierdos.

Impresión:
· Nódulos pulmonares bilaterales de naturaleza indeterminada. · Ateromatosis aórtica y de arterias coronarias. · Quiste hepático del lóbulo derecho y posible quiste en el lóbulo izquierdo. · Quistes renales izquierdos.